Descripción de hallazgos:
Árbol traqueo-bronquial principal permeable. Pulmones sin imágenes de condensación. No se observa nódulos pulmonares mayores a 3 mm. Superficies pleurales y pericardio sin alteraciones. Corazón de tamaño normal. Grandes vasos mediastínicos de calibre y trayecto normales. El tronco de la arteria pulmonar mide 23 mm, la aorta ascendente 32 mm y la aorta descendente 23 mm. No se observa linfonodos mediastínicos aumentados de tamaño. No se observan lesiones óseas destructivas en el esqueleto torácico. Pequeña hernia diafragmática posterior derecha de contenido adiposo. Pequeño nódulo con densidad de tejido adiposo en la región mamaria derecha, de 9 mm, posiblemente lipoma.

Impresión:
Examen sin evidencias de diseminación intratorácica.